TOMOGRAFÍA COMPUTADA DE TÓRAX
DESCRIPCIÓN DE HALLAZGOS: Examen técnicamente adecuado, con buena opacificación de la arteria pulmonar y sus ramas. No se observan defectos de llene endovasculares en el árbol arterial pulmonar compatibles con trombos. Tronco de la arteria pulmonar de 25 mm de diámetro. Relación VD/VI < 1. Ambos valores en rango normal. Grandes vasos mediastínicos sin alteraciones. Raiz aórtica de tamaño límite superior, mide 40 mm. No se observan linfonodos mediastínicos aumentados de tamaño. Corazón de tamaño normal. Superficies pleurales y pericardio sin alteraciones. Árbol traqueo-bronquial principal permeable. Pulmones adecuadamente insuflados, sin imágenes de condensación ni nódulos. Esqueleto torácico sin lesiones de aspecto agresivo. En el espesor del músculo subescapular izquierdo se identifica una imagen nodular de bordes definidos, con densidad adiposa, sugerente de una lesión de estirpe lipomatosa intramuscular.
IMPRESIÓN: Examen sin evidencias de tromboembolismo pulmonar o sobrecarga ventricular derecha. Lesión de estirpe lipomatosa intramuscular subescapular izquierda.